TC de tórax

Descripción de hallazgos:
Tráquea y bronquios principales permeables. En parénquima no observo nódulos ni masas pulmonares, tampoco hay signos de enfermedad intersticial. No se observa derrame pleural ni neumotórax. Las estructuras vasculares mediastínicas son de calibre normal, no se observa adenopatías mediastínicas. Corazón de tamaño normal. No hay derrame pericárdico.

Impresión:
Examen sin hallazgos de carácter patológico.